Tomografía computada de tórax

Descripción de hallazgos:
Vía aérea principal permeable. No se observan focos de condensación. Finas opacidades reticulares subpleurales en situación declive, probablemente hipoventilatorias. Nódulo de 6 mm en el límite del segmento medial y lateral del lóbulo medio (Imagen 145). Nódulo de 3 mm en el segmento posterior del lóbulo superior derecho (Imagen 110). Nódulo subpleural de 7 mm en relación a la cisura mayor del pulmón izquierdo (Imagen 124). Nódulo de 3 mm en el segmento basal posterior del lóbulo inferior izquierdo (Imagen 179). Nódulo de 3 mm en el segmento basal posterior del lóbulo inferior derecho (Imagen 159). Nódulo de 2 mm en el segmento basal posterior del lóbulo inferior derecho (Imagen 163). Superficies pleurales lisas. No se observa derrame pleural. Corazón de tamaño normal. Leve derrame pericárdico. Tenues calcificaciones coronarias. Grandes vasos del mediastino de calibre normal. No se observan adenopatías mediastínicas. Esqueleto torácico sin lesiones infiltrativas evidentes.

Impresión diagnóstica:
Nódulos pulmonares bilaterales de naturaleza indeterminada. Leve derrame pericárdico. Tenue ateromatosis coronaria.